DESCRIPCIÓN DE HALLAZGOS: Árbol traqueo-bronquial principal permeable. Nódulo sólido en el segmento superior del lóbulo inferior derecho, de 5 mm, sin cambios (imagen 136). Han aparecido algunas opacidades en vidrio esmerilado en el lóbulo inferior derecho periféricas y otras más tenues en el lóbulo inferior izquierdo. No se observan opacidades centrilobulillares en lóbulo inferior izquierdo descritas previamente. Superficie pleural y pericardio sin alteraciones. Corazón de tamaño normal. Grandes vasos mediastínicos de trayecto y calibre normales. No se observa linfonodos mediastínicos aumentados de tamaño. Reservorio en la pared torácica superior derecha, con extremo distal de catéter en vena cava superior. Esqueleto torácico sin alteraciones.
IMPRESIÓN DIAGNÓSTICA: Nódulo pulmonar del lóbulo inferior derecho, estable. Opacidades en vidrio esmerilado del lóbulo inferior derecho, posiblemente inflamatorias.